HALLAZGOS: Dispositivo de quimioterapia en hemitórax superior derecho con extremo de catéter en tronco venoso braquicefálico derecho. Tráquea y bronquios principales permeables. Han aumentado de tamaño los múltiples nódulos y masas pulmonares bilaterales, algunas confluyentes, a modo de ejemplo las de mayor tamaño se ubican en relación a las suturas en ambos lóbulos superiores, la de la derecha mide 43 x 33 mm y a izquierda 61 x 51 mm (antes 30 x 24 mm y 58 x 33 mm respectivamente), determinando compresión de los bronquios adyacentes. También hay amputación de las ramas para los lóbulos superiores de la arteria pulmonar y compresión de la vena cava superior, que presenta trayecto filiforme. Las masas se extienden al mediastino, la del lóbulo superior izquierdo al tejido adiposo prevascular. Han aparecido nuevas lesiones nodulares en el lóbulo medio y lóbulos inferiores. Leve derrame pericárdico sin cambios. Líquido pleural laminar izquierdo. Aorta torácica y arteria pulmonar de calibre conservado. Corazón de tamaño normal. Relación VD/VI < 1. La imagen lítica en manubrio esternal, sin cambios. Resto del esqueleto torácico sin nuevas lesiones evidentes.
IMPRESIÓN DIAGNÓSTICA: Nódulos y masas pulmonares bilaterales con extensión mediastínica, de mayor tamaño y número respecto a estudio previo, con compresión acentuada de la vena cava superior. Leve derrame pericárdico. Líquido pleural laminar izquierdo.